Hallazgos:
Árbol traqueobronquial principal permeable. Parénquima pulmonar sin imágenes de condensación ni nódulos sospechosos. Superficies pleurales y pericardio sin alteraciones. Corazón de tamaño normal. Algunas calcificaciones vasos coronarios y en el plano valvular mitral. Grandes vasos mediastínicos de trayecto y calibre conservados. Placas ateromatosas parcialmente calcificadas de la aorta y en vasos supraaórticos. Placa hipodensa parcialmente calcificada en arteria subclavia izquierda que determina una estenosis cercana a un 50% Arteria vertebral izquierda de aspecto hipoplásico con origen en el arco aórtico, como variante anatómica. No se observa linfonodos mediastínicos aumentados de tamaño. No se aprecia lesiones óseas traumáticas ni destructivas evidentes. Leve dilatación del esófago torácico.

Impresión:
Ateromatosis aortocoronaria y de vasos supraaórticos. Leve dilatación del esófago torácico.